Informe de TC de tórax
Hallazgos: Vía aérea principal traqueobronquial permeable. Lobectomía superior izquierda. No se observa signos de recidiva a nivel del muñón. Escaso patrón reticular bibasal. Nódulo sólido en el lobulo adosado a la cisura menor (imagen 86), de 6 mm, sin cambios con respecto a tomografia computada previa (4.11.2014). Cambios cicatriciales en lóbulo inferior izquierdo. Masa mediastínica paratraqueal izquierda de 59 x 29 x 38 mm bien delimitada, dependiente del lóbulo tiroideo izquierdo, de estructura heterogénea y con calcificaciones en su interior. En ambos lóbulos tiroideos se observa otros nodulos de menor tamaño. Superficies pleurales y pericárdicas sin alteraciones. Corazón de tamaño normal. El tronco de la arteria pulmonar mide 26 cm., y la aorta ascendente mide 36 mm. Adenopatia aortopulmonar de 14 mm (sin cambios con respecto a examen previo). Adenopatías hiliares derechas , la mayor de ellas de 17 mm , sin cambios. Esqueleto torácico sin lesiones destructivas.
Impresión diagnóstica: Control Ca pulmonar del LSI, sin evidencias de recidiva a nivel del muñón. Adenopatías hiliares derechas y aortopulmonar, estables en tamaño. Bocio multinodular intratorácico. Patron reticular de aspecto intersticial inespecifico en las bases pulmonares.